TC DE TÓRAX
DESCRIPCIÓN DE HALLAZGOS: Tráquea y bronquios principales permeables. Se observan dos nódulos pulmonares redondeados en el segmento basal anterior y posterior del lóbulo inferior derecho que miden 12 mm y 6 mm, otros nódulos en el segmento basal anteromedial del lóbulo inferior izquierdo, midiendo el mayor de ellos 9 mm. y, un nódulo redondeado en el segmento basal lateral del LII de 6 mm. Nódulo de 3 mm en el segmento lingular inferior. No observo imágenes de condensación. Superficies pleurales lisas, sin derrame. Grandes vasos mediastínicos de trayecto y calibre conservado. No observo linfonodos mediastínicos como hiliares ni parietales mayor a 10 mm. Corazón de tamaño conservado. Pericardio sin alteraciones. Lobectomía tiroidea derecha. Lóbulo tiroídeo izquierdo aumentado de tamaño, con imágenes nodulares hipodensas y calcificaciones.
IMPRESIÓN DIAGNÓSTICA: Nódulos pulmonares bibasales de naturaleza indeterminada. Podrían corresponder a lesiones secundarias. Bocio y nódulos tiroídeos izquierdos.